Descripción de hallazgos:
Árbol traqueo bronquial principal permeable. Pulmones adecuadamente insuflados, sin focos de condensación. Persisten los nódulos menores a 2 mm en el lóbulo superior izquierdo (imagen 80), segmento basal antero medial del lóbulo inferior izquierdo (imagen 97), segmento basal posterior del lóbulo inferior izquierdo (imagen 93), sin cambios respecto al estudio previo. Superficies pleurales sin alteraciones. Corazón de tamaño normal. Pericardio sin alteraciones. Grandes vasos mediastínicos de trayecto y calibre conservado. No se identifica linfonodos mediastínicos aumentado de tamaño. Esqueleto torácico sin alteraciones.

Impresión:
Pequeños nódulos pulmonares bilaterales de naturaleza indeterminada, sin cambios respecto al estudio previo.